TC de tórax

Descripción de hallazgos:
Vía aérea principal permeable. No se identifican focos de condensación ni nódulos sospechosos. Atelectasias subsegmentaria basales posteriores, mayor a izquierda. En este control, ya no se identifica derrame pleural bilateral. Corazón de tamaño normal. Prácticamente se ha resuelto el derrame pericárdico. Grandes vasos mediastínicos de calibre y trayecto conservados. Disminución de tamaño de los linfonodos mediastínicos prevasculares, subaórtico, paratraqueales superiores derechos, paraesofágicos y de la cadena mamaria interna izquierda. El de mayor tamaño a nivel paratraqueal superior derecho de 12 mm (previamente 15 mm.) Estabilidad del nódulo sólido de 22 x 24 mm en el mediastino prevascular, localizado por delante de la aorta ascendente y que contacta el pericardio. No se identifica alteraciones del tejido adiposo circundante, áreas quísticas ni calcificaciones. No se identifica lesiones óseas infiltrativas. Espondilosis dorsal.

Impresión diagnóstica:
Estabilidad del nódulo mediastínico prevascular, inespecífico. Dentro de las posibilidades puede corresponder a una adenopatía. Disminución de tamaño de las adenopatías mediastínicas. Prácticamente se ha resuelto el derrame pleural bilateral y pericárdico.